Informe de TC de tórax

Hallazgos:
Insuflación pulmonar adecuada. Se identifican numerosos nódulos pulmonares, los de mayor tamaño miden 4 mm en segmento posterior del LSD y 4,5 mm. en plano cisural mayor derecho. No presentan variaciones con respecto a control previo. No han aparecido nuevos nodulos. El árbol traqueobronquial principal se observa permeable. En mediastino se observa linfonodo paratraqueal, de 6 mm de diámetro. Las estructuras vasculares mediastínicas no presentan alteraciones. Corazón de tamaño normal. No observo derrame pericárdico. No observo derrame pleural.

Impresión:
Nódulos pulmonares bilaterales estables en tamaño.